TOMOGRAFÍA COMPUTADA DE TÓRAX
DESCRIPCIÓN DE HALLAZGOS: Árbol traqueo-bronquial principal permeable. No se observan focos de condensación ni opacidades en vidrio esmerilado. Tenues opacidades reticulares en el lóbulo superior derecho, lóbulo medio y lóbulo inferior derecho. Atelectasias subsegmentarias en segmentos basales de ambos lóbulos inferiores, mayores a derecha y en la língula. Superficies pleurales sin alteraciones. Corazón aumentado de tamaño a expensas de cavidades izquierdas. Leve derrame pericárdico. Calcificaciones coronarias y en el plano valvular aórtico. El tronco de la arteria pulmonar mide 38 mm. El resto de los grandes vasos mediastínicos son de trayecto y calibre habitual. Ateromatosis calcificada de vasos supraaórticos y aorta. No se observan linfonodos mediastínicos aumentados de tamaño. Hernia hiatal con ascenso del fondo y parte del cuerpo gástrico, no complicada. Esqueleto torácico sin lesiones de aspecto agresivo. Marcada hipercifosis dorsal.
IMPRESIÓN: Examen sin evidencia de neumonía. Tenues opacidades reticulares derechas, inespecíficas. Cardiomegalia a expensas de cavidades izquierdas. Leve derrame pericárdico. Ateromatosis aortocoronaria y vasos supraaórticos. Dilatación del tronco de la arteria pulmonar. Hernia hiatal, no complicada.